Tomografía computada de tórax
Hallazgos: Tráquea y bronquios principales permeables. Nódulo sólido de 5 mm del segmento superior del lóbulo inferior derecho sin cambios. Foco de vidrio esmerilado del segmento apicoposterior de lóbulo superior izquierdo sin cambios de densidad ni de extensión. No han aparecido otros nódulos pulmonares ni focos de condensación. Cisura accesoria del lóbulo inferior derecho. Superficies pleurales sin alteraciones. Corazón de tamaño normal. Pericardio fino. Grandes vasos mediastínicos de trayecto y calibre normal. Ateromatosis cálcica de la aorta. Hernia hiatal de 96 mm con ascenso de cuerpo y fondo gástrico, a través de un anillo de 18 mm, de mayor tamaño respecto a estudio previo. No se observan linfonodos mayores de 10 mm Esqueleto torácico sin lesiones destructivas. No se calcificaciones mamarias derechas.
Impresión: Nódulo pulmonar sin cambios de tamaño. Foco de vidrio esmerilado del lóbulo superior izquierdo sin cambios de densidad ni extensión. Voluminosa hernia hiatal. Ateromatosis aórtica.